Informe de TC de tórax

Hallazgos:
Tráquea y bronquios principales permeables. Pequeña opacidad nodular de 3 mm en segmento apical del lóbulo superior derecho, sin cambios respecto a estudio previo. Nódulo pulmonar del lóbulo inferior izquierdo se ha resecado, existe imagen de stapler en el parénquima pulmonar a este nivel. No observo nuevos nódulos pulmonares. Reservorio de quimioterapia en pared torácica superior izquierda con extremo distal de catéter en vena cava superior. No hay adenopatías mediastínicas. Corazón y los grandes vasos del mediastino de calibre y trayecto normales.

Impresión:
Control de resección de nódulo pulmonar lóbulo inferior izquierdo. No observo nuevos nódulos pulmonares. Resto sin cambios.